Tomografía computada de tórax
Descripción de hallazgos: Vía aérea principal permeable. No se observa imágenes de condensación. Al comparar con exámenes previos, no se observa variación significativa del tamaño de los nódulos pulmonares bilaterales. Tampoco han aparecido nuevos nódulos. No se observa derrame pleural ni neumotórax. Grandes vasos mediastínicos de trayecto y calibre normales. Corazón de tamaño normal. Linfonodos mediastínicos de tamaño normal.
Impresión: Pequeño nódulos pulmonares bilaterales, estables en tamaño.